Tomografía computada de tórax

Descripción de hallazgos:
Tráquea permeable. Numerosos nódulos sólidos pulmonares de distribución al azar. Los de mayor tamaño en el segmento medial del LID de hasta 33 mm y en el segmento apical del LID de 28 mm, cavitada, compatible con metástasis asociado a áreas de engrosamiento septal nodular sugerentes de linfangitis carcinomatosa. Nódulo de similares características adyacente al bronquio fuente izquierdo de 36 mm de diámetro que se extiende hasta este último sin ocluirlo. No observo derrame pleural. Pericardio sin alteraciones. Silueta cardíaca de tamaño normal. Principales vasos mediastínicos de trayecto y calibre normales. Ateromatosis cálcica del arco aórtico. Adenopatías hiliares derechas de hasta 21 mm y supraclavicular izquierda de 15 mm. Esqueleto torácico sin lesiones infiltrativas evidentes.

Impresión diagnóstica:
Metástasis pulmonares bilaterales asociado a signos de linfangitis carcinomatosa. Adenopatías mediastínicas bilaterales y supraclavicular izquierda.